TC de tórax
Hallazgos: Examen adquirido parcialmente espirado asociado a artefacto de movimiento lo que degrada la calidad de la imagen. Existe buena opacificación de la arteria pulmonar y sus ramas. No se observan defectos de llene en el árbol arterial pulmonar compatibles con trombos. Tronco de la arteria pulmonar de 28 mm de diámetro. Cámaras cardiacas de tamaño conservado, con relación VD/VI < 1. Grandes vasos mediastínicos sin alteraciones. Adenopatía paraaórtica de 10 mm, inespecífica. No se observan otros linfonodos mediastínicos aumentados de tamaño. Superficies pleurales y pericardio sin alteraciones. Árbol traqueo-bronquial principal permeable. Escasas secreciones traqueales y en ambos bronquios principales. Pequeño traqueocele posterior derecho. Leve engrosamiento de paredes bronquiales. Pulmones impresionan hipoinsuflados, con opacidades en vidrio esmerilado en las zonas posteriores de forma bilateral, posiblemente en el contexto de hipoventilación. No se identifican imágenes de condensación ni nódulos mayores de 5 mm. Enfisema paraseptal y centrolobulillar de predominio en lóbulos superiores, de leve cuantia. Discreto acuñamiento anterior del cuerpo vertebral de T9. Resto del esqueleto torácico visible sin lesiones traumáticas ni destructivas evidentes.
Impresión diagnóstica: Examen sin evidencias de tromboembolismo pulmonar. Enfisema pulmonar leve. Signos inflamatorios bronquiales de leve cuantía. Adenopatía paraaórtica inespecífica.